TC de tórax

Hallazgos:
Árbol tráqueo-bronquial principal permeable. Grandes vasos mediastínicos de trayecto y calibre normal. Pulmones bien insuflados, sin imágenes de condensación ni nódulos. Opacidad en vidrio esmerilado en el segmento anterior del lóbulo superior derecho, inespecífica. Bandas atelectásicas subsegmentarias en ambas bases pulmonares y otras más pequeñas en língula y lóbulo medio. No se observa derrame pleural. No se observa linfonodos mediastínicos aumentados de tamaño. Corazón de tamaño normal. Nódulo tiroideo derecho.

Impresión:
Opacidad en vidrio esmerilado en el lóbulo superior derecho, inespecífica Bandas atelctásicas bilaterales. Nódulo tiroideo derecho.